TOMOGRAFÍA COMPUTADA DE TÓRAX
DESCRIPCIÓN DE HALLAZGOS: No se identifican defectos de llene compatibles con trombos en el árbol arterial pulmonar evaluable. Leve dilatación de cámaras cardíacas derechas. Calcificaciones en el plano del anillo aórtico y vasos coronarios. Tronco de la arteria pulmonar dilatado, mide 34 mm. Leve dilatación de aorta la ascendente distal y del segmento proximal descendente, que miden 46 mm y 41 mm respectivamente, con algunas calcificaciones parietales. Restantes segmentos de la aorta torácica de calibre conservado. Pericardio sin derrame. No se observa derrame pleural. Persiste sin cambios el patrón intersticial difuso fibrosante. En particular las áreas de opacidad en vidrio esmerilado no han variado significativamente ni se han agregado nuevos focos de condensación. Las bronquiectasias y bronquiectasias por tracción, así como las áreas de panalización, tampoco muestran cambios. Algunos de los focos en vidrio esmerilado en los lóbulos superiores, lóbulo medio y ambos lóbulos inferiores son de ubicación peribroncovascular . Resto del estudio sin nuevos hallazgos.
IMPRESIÓN: Estudios sin evidencia de tromboembolismo pulmonar. Signos de enfermedad pulmonar intersticial fibrosante, sin cambios. No se han agregado nuevos focos de condensación. Leve dilatación del tronco de la arteria pulmonar y de cavidades cardíacas derechas, lo que puede traducir hipertensión pulmonar.